TC de tórax
Hallazgos: Se observa contraste adecuado de la arteria pulmonar y sus ramas. El tronco de la arteria pulmonar se observa de calibre normal. No se observa defectos de llene sugerentes de trombos. Derrame pleural bilateral de moderada cuantía. Condensación de ambos lóbulos inferiores prácticamente global. Posiblemente corresponde a fenómenos de atelectasia pasiva secundario a derrame pleural . El árbol traqueo bronquial principal se observa permeable. Cámaras cardiacas de tamaño dentro de rangos normales. Fracturas costales bilaterales, fractura dorsal, fractura de escapula izquierda.
Impresión: Examen negativo para tromboembolismo pulmonar. Derrame bilateral y condensaciones de los lóbulos inferiores.